TC de tórax
Hallazgos: Árbol tráqueo-bronquial principal permeable. Pulmones bien insuflados, sin imágenes de condensación. Pequeños nódulos calcificados en ambos campos pulmonares. Pequeñas bandas de aspecto cicatricial basales izquierdas. Corazón de tamaño normal. Grandes vasos mediastínicos de trayecto y calibre normal. El tronco de arteria pulmonar mide 25 mm, la aorta ascendente 28 mm y la descendente 20 mm. No se observa derrame pleural ni pericardico. No se observan linfonodos mediastínicos aumentados de tamaño. Se visualiza el reservorio de quimioterapia en hemitórax izquierdo, con extremo distal en tronco venoso braquiocefálico izquierdo. Pequeña hernia diafragmática posterior izquierda.
Impresión: Sin evidencias macroscópicas de diseminación intratoracica de su enfermedad de base.